TC de tórax
Descripción de hallazgos: Examen técnicamente adecuado, con buena opacificación de la arteria pulmonar y sus ramas. No se observan defectos de llene en el árbol arterial pulmonar compatibles con trombos. Tronco de la arteria pulmonar de 22 mm de diámetro. Cámaras cardiacas de tamaño conservado, con relación VD/VI < 1. Pequeñas placas de ateroma calcificadas en arterias coronarias. Grandes vasos de calibre y trayectos conservados. Algunas placas de ateroma calcificadas aórticas y de vasos supraórticos. Linfonodos mediastínicos precarinales e hiliares derechos de hasta 13 mm. Superficies pleurales y pericardio sin alteraciones. Árbol traqueo-bronquial principal permeable. Atelectasias subsegmentarias del segmento anterior del lóbulo superior derecho. Masa pulmonar en el segmento apical del lóbulo superior derecho de 46 x 30 x 48 mm con algunos imágenes periféricas de relleno alveolar, presenta un realce heterogéneo en fase venosa con un centro hipovascular. Esqueleto torácico sin lesiones. Nódulo suprarenal derecho de 18 mm de naturaleza indeterminada.
Impresión: Examen sin evidencias de tromboembolismo pulmonar. Masa pulmonar en el lóbulo superior derecho de naturaleza indeterminada asociada a algunas adenopatías mediastínicas. Considerar dentro de los diagnósticos diferenciales etiología inflamatoria-infecciosa o neoplásica. Ateromatosis aórtica, de ramas supraórticas y coronarias. Nódulo suprarenal derecho de naturaleza indeterminada. Se sugiere evaluar en forma dirigida.